TC de tórax
Descripción de hallazgos: Aorta de calibre y trayecto normales, permeable. No se observan imágenes sugerentes de disección, hematoma intramural ni placas ulceradas. Arteria pulmonar de calibre normal, permeable, adecuadamente contrastada. No se observan defectos de llene sugerente de tromboembolismo pulmonar. Pulmones bien insuflados. No se observan focos de condensación ni masas pulmonares. No se observa derrame pleural ni neumotórax. Corazón de tamaño normal. No se observa derrame pericárdico. No se observa adenopatías mediastínicas. Tráquea y bronquios principales permeables.
Impresión: Examen sin hallazgos patológicos.